Informe de TC de tórax
Descripción de hallazgos: Árbol tráqueo-bronquial principal permeable. Grandes vasos mediastínicos de trayecto normal. La arteria pulmonar mide 32 mm Pulmones bien insuflados, sin imágenes de condensación. Nódulo de 5 mm en el segmento anterior del LSD. Nódulos de 6 en segmento medial del LM. Hay otros nódulos de 3 mm o menos. No se observa derrame pleural. Linfonodo en ventana aorto pulmonar levemente aumentado de tamaño. Corazón aumentado levemente de tamaño. Engrosamiento y calcificaciones en la válvula aórtica. Cambios degenerativos en columna dorsal.
Impresión: Aumento de calibre del tronco de la arteria pulmonar que puede estar en el contexto de una hipertensión pulmonar. Valvulopatía aórtica. Pequeños nódulos bilaterales de naturaleza indeterminada.